TC de tórax
Antecedentes: Neoplasia tiroidea operada. Metástasis pulmonares. Se compara con tomografía de enero de 2018
Hallazgos: Han sido resecadas metástasis pulmonares superiores derechas, con suturas a este nivel. El resto de los nódulos pulmonares persiste sin cambios significativos de tamaño de hasta 7 mm de diámetro. Ha aparecido un nódulo de 7 mm en el lóbulo inferior izquierdo adyacente a la pleura mediastínica (imagen 168). No se observan focos de condensación. Superficies pleurales normales. Aorta torácica y arteria pulmonar de calibre conservado. Corazón de tamaño normal. Linfonodos hiliares y mediastínicos normales. Estructura ósea sin lesiones destructivas o infiltrativas. Pequeño cálculo renal derecho.
Impresión diagnóstica: Nódulos pulmonares bilaterales sin cambios significativos. Aparición de un nódulo pulmonar en el lóbulo inferior izquierdo. Se sugiere control.